Informe de TC de tórax
Hallazgos: Vía aérea principal permeable. Divertículo de 22 mm en el aspecto inferior del bronquio fuente izquierdo. Escasa cantidad de neumomediastino, sin cambios inflamatorios del tejido adiposo a este nivel. Pulmones poco insuflados, sin imágenes de condensación. Atelectasias subsegmentarias basales derechas. No se identifica derrame pleural ni neumotórax. Corazón de tamaño normal. No se identifica derrame pericárdico. Tronco de la arteria pulmonar de 30 mm. Resto de los grandes vasos mediastínicos de trayecto y calibre normales. No se observan linfonodos mediastínicos aumentados de tamaño. No se identifica lesiones óseas traumáticas ni destructivas.
Impresión: Neumomediastino de minima cuantía, sin cambios inflamatorios. Leve dilatación del tronco de la arteria pulmonar.